TC de tórax
Hallazgos: Árbol tráqueo-bronquial principal permeable. Grandes vasos mediastínicos de trayecto y calibre normales. Pulmones bien insuflados, condensación apical izquierda. Escasas imágenes de enfisema pulmonar. Opacidades lineales irregulares peiféricas difusamente distribuidas No se observa derrame pleural. No se observa linfonodos mediastínicos aumentados de tamaño. Corazón de tamaño normal. Placas calcificadas en aorta y arterias coronarias.
Impresión: Foco de fibrosis apical izquierda. Signos de enfermedad pulmonar intersticial leve sin características típicas de UIP Ateromatosis aortica y coronaria.